Informe de TC de tórax

Antecedentes:
Cáncer de mama.

Descripción de hallazgos:
Árbol traqueo-bronquial principal permeable. No se identifican imágenes de condensación. Pequeñas opacidades nodulares subsólidas de entre 2 y 4 mm en lóbulo superior derecho (imagen 115), adosada a la cisura (imagen 121), en lóbulo medio (imagen 136) en segmento basal posterior del lóbulo inferior derecho (imágenes 172 y 207). Superficies pleurales y pericardio sin alteraciones. Grandes vasos mediastínicos de calibre y trayecto conservados. Corazón de tamaño normal. No se identifican adenopatías mediastínicas ni hiliares. Tampoco se observan adenopatías en las cadenas mamarias internas ni axilares. Esqueleto torácico sin lesiones de aspecto destructivo ni infiltrativo evidentes.

Impresión:
Pequeños nódulos pulmonares sub sólidos derechos, indeterminados.